TC de tórax

Descripción de hallazgos:
Tráquea y bronquios permeables, de calibre conservado. Leves cambios cicatriciales apicales bilaterales, mayor a derecha. No se observan focos de condensación, ni nódulos sospechosos. Superficies pleurales normales, sin derrame. Grandes vasos del mediastino de trayecto y calibre normal. Corazón de tamaño normal. No se observan adenopatías hiliares o mediastínicas. No se observa lesiones óseas.

Impresión:
Leves cambios cicatriciales apicales.